Tomografía computada de tórax

Hallazgos:
Árbol traqueo-bronquial principal permeable. Pequeño nódulo subsólido de 5 mm de diámetro en segmento lateral de lóbulo medio, sin signos sospechosos. No se observa focos de condensación. Corazón de tamaño normal. No se observa linfonodos mediastínicos mayores a 10 mm. Grandes vasos mediastínicos de trayecto y calibre conservados. Pequeña hernia hiatal. No se observan lesiones traumáticas ni infiltrativas en esqueleto torácico.

Impresión diagnóstica:
Examen sin hallazgos significativos.